Tomografía computada de tórax

Antecedentes:
Paciente con leucemia aguda en quimioterapia. Se solicita tac de control (infección fúngica pulmonar). Se cuenta con estudios tomográficos previos, el más reciente de mayo de 2020 para comparar.

Descripción de hallazgos:
Vía aérea central principal permeable. Significativa resolución de los múltiples nódulos pulmonares y del foco de condensación en la língula, persistiendo sólo escasos nódulos que no superan los 3 mm, algunos con centro radiolúcido y que se correspondían los nódulos de mayor tamaño en el estudio previo. El foco de condensación de la língula también se ha resuelto, observando actualmente tenues densidades en vidrio esmerilado. Los nódulos con patrón de calcificación benigna, no muestran cambios. No han aparecido nuevos focos de condensación ni nódulos pulmonares. No observo derrame pleural ni pericárdico. Corazón de tamaño normal. Calcificaciones coronarias. Grandes vasos mediastínicos de calibre y trayecto normal. Algunas placas parietales calcificadas en arco de la aorta y en arteria subclavia izquierda. Linfonodos mediastínicos menores de 10 mm. Lesiones escleróticas en cuerpos vertebrales dorsales sin cambios. Bocio multinodular sin cambios. Vía venosa central izquierda, con extremo distal en aurícula derecha.

Impresión:
Resolución del foco de condensación lingular y de la mayoría de los nódulos pulmonares, persistiendo sólo escasos nódulos de significativo menor tamaño. Resto sin nuevos hallazgos.